Tomografía computada de tórax
Hallazgos: Vía aérea central permeable. Masa de lóbulo superior izquierdo de 42 mm, que contacta el bronquio segmentario anterior. Nódulos pulmonares espiculados en el lóbulo inferior y superior derechos de hasta 12 mm. Conglomerado de adenopatías en hilio izquierdo, con necrosis central. Adenopatías mediastínicas paratraqueales y subcarinales parcialmente confluentes. Múltiples adenopatías supraclaviculares, axilares bilaterales, de mayor tamaño en la axila izquierda, donde alcanzan hasta 7 cm. No observo lesiones óseas destructivas. Corazón de tamaño normal, grandes vasos del mediastino de calibre conservado. No hay evidencia de derrame pleural o pericárdico.
Impresión diagnóstica: Masa pulmonar del lóbulo superior izquierdo y nódulos pulmonares contralaterales, de aspecto neoplásico. Voluminosas adenopatías mediastínicas, axilares bilaterales, y supraclaviculares de aspecto neoplásico , sugerentes de cuadro linfoproliferativo.